Informe de TC de tórax
Hallazgos: Tráquea y bronquios principales permeables. Pulmones adecuadamente insuflados. No se observan focos de condensación. Engrosamiento intersticial subpleural en relación a zonas de declive de los lóbulos inferiores, língula y lóbulo medio. No se observa panalización. Escasas bronquiectasias por tracción en la língula y LM. No se observan imágenes nodulares. Pleuras y pericardio sin alteraciones. Corazón de tamaño normal. Grandes vasos mediastínicos de calibre y trayecto conservado. Placas pequeñas de ateroma calcificado en arco aórtico. Linfonodos mediastínicos e hiliares de aspecto y tamaño conservado. Esqueleto torácico sin lesiones infiltrativas o traumáticas evidentes. Nódulo tiroideo izquierdo hipodenso de 10 mm.
Impresión: Examen sin evidencia de diseminación torácica tumoral. Signos de enfermedad pulmonar intersticial inicial. Ateromatosis aórtica. Nódulo tiroideo izquierdo.